Informe de TC de tórax

Antecedentes clínicos:
Exteriorización de electrodos epicárdicos.

Descripción de hallazgos:
Cable epicárdico con su extremo proximal adosado a la pared lateral de la aurícula derecha. Su extremo distal abandona el mediastino a nivel del epigastrio, con un haz exteriorizado a piel y otro en el espesor del músculo recto anterior derecho. Otro cable epicárdico se ubica en mediastino prevascular con su extremo proximal a la altura de la cuarta asa de alambre de esternotomía, rodeado por un tejido de partes blandas de aproximadamente 18 mm en su eje transverso y 22 mm en el eje craneocaudal, que posiblemente representa tejido granulatorio. Su extremo distal atraviesa el músculo recto anterior y se ubica en el celular subcutáneo epigástrico. Tráquea y bronquios principales permeables. Estructuras vasculares mediastínicas de trayecto y calibre normales. Prótesis valvular aórtica y de la porción ascendente de la aorta. Nose observa colecciones periprotésicas. Corazón de tamaño normal. No se observa derrame pericárdico. Superficie pleural lisa. No se observa derrame pleural.